Informe de TC de tórax

Hallazgos:
Árbol traqueo-bronquial principal permeable. Pulmones adecuadamente insuflados, sin imágenes de condensación ni nódulos sospechosos. Leve enfisema paraseptal de predominio apical izquierdo, y moderado centroacinar parcialmente confluente hacia los lóbulos superiores. Superficies pleurales y pericardio sin alteraciones. Corazón de tamaño normal. Grandes vasos mediastínicos de trayecto y calibre normales. Placas hipodensas con fina calcificación en al arco aórtico y en el origen de la arteria subclavia izquierda. No se observan linfonodos mediastínicos aumentados de tamaño. Nódulo mamario izquierdo de 21 mm con retracción del pezón. Esqueleto torácico sin lesiones destructivas evidentes. Cambios degenerativos subsegmentarios de la columna dorsal.

Impresión diagnóstica:
Examen sin evidencia de diseminación intratorácica del primario conocido. Nódulo mamario izquierdo. Leve enfisema paraseptal y moderado centroacinar.